Informe de TC de tórax
Descripción de hallazgos: Examen con adecuada opacificación de la arteria pulmonar y sus ramas. No se observan defectos de llene en el árbol arterial pulmonar compatibles con trombos. Tronco de la arteria pulmonar de 29 mm de diámetro. Cámaras cardiacas de tamaño conservado, con relación VD/VI < 1. Grandes vasos mediastínicos sin alteraciones. Ateromatosis cálcica aorto-coronaria. No se observan linfonodos mediastínicos aumentados de tamaño. Marcapaso bicameral con electrodos con extremos distales bien posicionados en aurícula y ventrículo derechos respectivamente Superficies pleurales y pericardio sin alteraciones. Árbol traqueo-bronquial principal permeable. Pulmones hipoinsuflados, con elevación de ambos hemidiafragmas asociado a atelectasias pasivas de los segmentos basales adyacentes. Tornillos metálicos en relación a cabeza humeral izquierda.
Impresión: Examen sin evidencias de tromboembolismo pulmonar. Ateromatosis aorto-coronaria. Atelectasias en ambas bases pulmonares.